INFORME DE TC DE TÓRAX
DESCRIPCIÓN DE HALLAZGOS: Árbol tráqueo-bronquial principal con algunas secreciones intraluminales, como variante anatómica presenta un bronquio traqueal a derecha. Dilatación aneurismática de la aorta desde el segmento proximal de la aorta ascendente donde mide 4.1 cms, siendo de mayor calibre a nivel del arco áortico donde mide 5.4 cms con extensión hacia distal. La aorta descendente cruza la línea media situándose en mediastino posterior derecho, con un diámetro maximo de 4 cms, a nivel abdominal se vuelve reposicionar en línea media con un diámetro a nivel de la union toracoabdominal de 3.6 cms. Presenta un trombo mural a nivel del arco áortico, sin presentar flap de disección ni hematoma intramural. Placas ateromatosas calcicas parietales de la aorta torácica en toda su extensión y de arterias coronarias. Opacidades pulmonares basales posteriores difusas bilaterales en vidrio esmerilados con aspecto de fenómenos hipoventilatorios. No se observa derrame pleural. No se observa linfonodos mediastínicos aumentados de tamaño. Corazón de tamaño normal.
IMPRESIÓN: Aneurisma de la aorta torácica, sin signos de complicación actualmente. Trombo mural a nivel del arco aortico. Ateromatosis calcica de la aorta torácica y arterias coronarias.